INFORME DE TC DE TÓRAX
DESCRIPCIÓN DE HALLAZGOS: Árbol traqueo-bronquial principal permeable. No se identifica focos de condensación. Persisten los numerosos nódulos pulmonares subsólidos bilaterales de entre 3 y 7 mm, de distribución aleatoria (imágenes 57, 60, 104, 143, 157 y 165), sin cambios significativos de tamaño. A modo de ejemplo los de mayor tamaño de 7 y 6 mm se localizan en el segmento posterior del lóbulo superior derecho (imagen 60) y en el segmento medial del lóbulo medio (imagen 165) respectivamente. No se han agregado nuevos nódulos pulmonares. Superficies pleurales y pericardio sin alteraciones. Corazón de tamaño normal. Grandes vasos mediastínicos de trayecto y calibre normales. Arteria subclavia derecha aberrante, como variante anatómica. No se observa linfonodos mediastínicos aumentados de tamaño. Pequeñas imágenes óseas líticas de contornos bien delimitados, principalmente en el esqueleto axial, sin cambios. Lesión hipodensa hepática de 16 mm en segmento V, sin cambios, no caracterizable en este estudio no contrastado.
IMPRESIÓN DIAGNÓSTICA: Nódulos pulmonares subsólidos bilaterales, estables en tamaño y número.